INFORME DE TC DE TÓRAX
DESCRIPCIÓN DE HALLAZGOS: Examen limitado por artefacto de movimiento respiratorio y adquisición en espiración. Tráquea y bronquios fuentes permeables, con secreciones en su lumen. El bronquio lobar inferior izquierdo se encuentra ocupado completamente por contenido hipodenso. Atelectasia parcial del lóbulo inferior derecho. Foco de condensación y atelectasia del lóbulo inferior izquierdo y del segmento lingular inferior . Opacidades en vidrio esmerilado de distribución en parche en lóbulos superiores, mayor a izquierda. Escasas imágenes de enfisema paraseptal y centrolobulillar en el lóbulo superior derecho. Derrame pleural bilateral leve. No se observa neumotórax. Grandes vasos mediastínicos permeables y de calibre conservado. Corazón discretamente aumentado de tamaño. Linfonodos mediastínicos, axilares y cervicales inferiores levemente aumentados de tamaño. Catéter central derecho con extremo en vena cava superior. Esqueleto torácico sin lesiones destructivas.
IMPRESIÓN: Condensación y atelectasia completas del lóbulo inferior izquierdo, con signos de obstrucción bronquial posiblemente por secreciones. Considerar neumonía aspirativa. Condensación y atelectasia parcial lingular. Atelectasia parcial del lóbulo inferior derecho. Leve derrame pleural bilateral. Cardiomegalia leve.